INFORME DE TC DE TÓRAX

HALLAZGOS:
En la línea media, y con epicentro en el manubrio esternal, se identifica una gran masa de partes blandas expansiva y polilobulada, mixta, con formación de matriz ósea - condroide y comportamiento agresivo predominantemente lítico, que se extiende lateralmente a la pared torácica anterior, hacia posterior al mediastino anterior y hacia superior a la región cervical izquierda en sus compartimentos central y anterior. Impresiona infiltrar bilateralmente los arcos anteriores de las 3 primeras costillas, los planos musculares de los músculos pectorales, escalenos y esternocleidomastoideos, además de algunas estructuras vasculares venosas regionales, principalmente tronco venoso innominado y vena yugular interna izquierda, además de comprimir la vena cava superior, que muestra flujo filiforme, con el consiguiente desarrollo de circulación colateral torácica anterior, paravertebral y a través de los afluentes del sistema ácigos. Mide aproximadamente 193 x 85 x 144 mm en sus ejes mayores, predominando su diámetro transverso. Adenopatías cervicales anteriores bilaterales y axilares derechas de hasta 16 mm, una de éstas últimas con centro hipodenso y calcificaciones. No se observan linfonodos mediastínicos aumentados de tamaño. Árbol traqueo-bronquial principal permeable. Pulmones sin imágenes de condensación. Nódulos pulmonares sólidos (al menos 7) de distribución aleatoria, de entre 3 y 15 mm en ambos pulmones, el mayor de ellos con calcificaciones excéntricas adyacente a la cisura mayor en el LID (imagen 258). Superficie pericárdica sin alteraciones. No se identifica derrame pleural. Corazón de tamaño normal. Aorta, arteria pulmonar y troncos supraaórticos permeables y de calibre normal. Catéter venoso en vena cava inferior, con extremo distal en el plano de la válvula tricúspide. Leve edema del plano subcutáneo de la pared torácica anterior, adyacente a la lesión neoplásica antes descrita. Clips quirúrgicos en el lecho vesicular. Leve dilatación de la vía biliar extrahepática, mide hasta 8 mm, sin un factor obstructivo identificable. Nódulo sólido suprarrenal derecho de 16 mm. Vena renal izquierda de curso retroaórtico, como variante anatómica.

IMPRESIÓN:
Extensa masa de partes blandas neoplásica con aparente origen óseo en el manubrio esternal, con infiltración de estructuras de la pared torácica y vasculares venosas mediastínicas, que puede corresponder a un osteosarcoma o a un condrosarcoma. Adenopatías cervicales bilaterales y axilares derechas y nódulos pulmonares bilaterales de aspecto metastásico. Nódulo suprarrenal derecho de naturaleza indeterminada. Leve dilatación de la vía biliar extrahepática de causa no evidente.